Informe de TC de tórax

Hallazgos:
Árbol tráqueo bronquial principal permeable. Nódulos y opacidades nodulares pulmonares bilaterales, alguno de ellos calcificados, la mayor de ellas alargada, peribroncovascular, en el segmento lingular superior, de 22mm aproximadamente. Focos de relleno alveolar y áreas de vidrio esmerilado, periféricos, mal definidos. En los segmentos posterior del LSD, anterior del LSI y en lóbulos inferiores, mayor a derecha. No se observa derrame pleural. Pericardio fino. Corazón de tamaño normal. En este estudio no angiográfico se observa dilatación y falta de representación de ramas arteriales pulmonares para los segmentos basal anterior y posterior del LID y subsegmentarias izquierdas. El tronco de la arteria pulmonar se observa de calibre normal. Adenopatías subaórticas, subcarinales, paraesofágicas e hiliares bilaterales aumentadas de tamaño, algunas de ellas calcificadas, la mayor subaórtica de 19 mm. Esqueleto torácico sin lesiones óseas infiltrativas evidentes.

Impresión:
Nódulos y opacidades nodulares pulmonares bilaterales, compatibles con implantes secundarios. Signos de tromboembolismo pulmonar de aspecto reciente, segmentario y subsegmentario bilateral. Compromiso alveolar bilateral que probablemente corresponde a infarto-hemorragia alveolar. Adenopatías mediastínicas aumentadas de tamaño. Se informa telefónicamente a enfermera de sala EU [NOMBRE].